Informe de TC de tórax
Descripción de hallazgos: Árbol traqueobronquial principal permeable. Elevación del hemidiafrgama izquierdo. Pequeñas áreas de relleno alveolar periféricas basales izquierdas. Bandas atelectásicas en los lóbulos inferiores. Nódulo de 3 mm en el segmento apical del lóbulo superior derecho. No se observa derrame pleural ni neumotórax. Corazón de tamaño aumentado, principalmente a expensas del ventrículo izquierdo. Calcificaciones en arterias coronarias. Grandes vasos mediastínicos de trayecto y calibre normales, con placas ateromatosas calcificadas parietales aórticas. No se observan linfonodos mediastínicos aumentados de tamaño. Hernia hiatal por deslizamiento.
Impresión: Pequeño nódulo pulmonar derecho de naturaleza indeterminada. Ateromatosis cálcica aórtica y de arterias coronarias. Cardiomegalia leve. Hernia hiatal por deslizamiento.